Tomografía computada de tórax

Hallazgos:
Glándula tiroides severamente aumentada de tamaño de forma difusa, con parénquima heterogéneo y con algunas calcificaciones en su interior. Desde el lóbulo izquierdo la glándula se prolonga en el tórax a modo de una masa hasta la carina por lateral y posterior a la tráquea, determinando compresión y desplazamiento de ella hacia la derecha y anterior, siendo 5 mm el menor diámetro coronal a la altura del tronco arterial braquicefálico derecho. El esófago se encuentra comprimido y desplazado hacia el lado izquierdo y posterior, con dilatación proximal de él. La estructuras vasculares adyacentes están desplazadas. La masa tiroidea se observa medial al arco aórtico Pulmones adecuadamente insuflados, sin imágenes de condensación ni nódulos. Superficies pleurales y pericardio sin alteraciones. Corazón de tamaño normal. Ateromatosis coronaria. En situación paratraqueal superior derecha se observan linfonodos levemente aumentados de tamaño de hasta 11 mm. La arteria pulmonar mide 31 mm. Ateromatosis aortica. . Hemangioma en cuerpo de la 8° vertebra dorsal. Aerobilia como hallazgo incidental.

Impresión:
Gran bocio intratorácico con desplazamiento y compresión traqueal y esofágica. Ateromatosis aortocoronaria.